HALLAZGOS: Árbol traqueo bronquial principal permeable. Se mantienen innumerables nódulos espiculados de distintos tamaños, similares a estudio previo. A modo de ejemplo el nódulo en el segmento basal medial del lóbulo inferior derecho, mide 1.5 cm, el nódulo del segmento superior del lóbulo inferior izquierdo mide 12 mm y el nódulo del segmento ápico-posterior del lóbulo superior izquierdo mide 14 mm. No hay signos de linfangitis carcinomatosa. No se observa derrame pleural. Corazón de tamaño normal. Grandes vasos mediastínicos de calibre y trayecto conservado. El tronco de la arteria pulmonar mide 24 mm. La aorta ascendente mide 28 mm y la descendente 25 mm de diámetro respectivamente. No se observan evidencias de tromboembolismo pulmonar. No se observan adenopatías mediastínicas adementadas de tamaño. Esófago torácico de características tomográficas conservadas. En relación a la masa cervical inferior izquierda descrita en examen previo, se observa de similar tamaño aunque de menor definición. Lesión esclerótica en cuerpo vertebral de C7
IMPRESIÓN: Múltiples nódulos pulmonares y masa infiltrativa cervical izquierda sin cambios significativos respecto a examen previo. Imagen esclerótica de C7 no presente en estudio anterior.